DESCRIPCIÓN DE HALLAZGOS: En este estudio sin fase angiografica para evaluar adecuadamente las arterias pulmonares, se aprecia imágenes compatibles con defectos de llene parcial en las ramas de la arteria pulmonar para los segmentos basales del LII, sugerentes de trombos. Destaca opacidad triangular de base pleural en el segmento superior del LII, asociado a opacidad en vidrio esmerilado adyacente, sugerente de infarto. Árbol traqueo-bronquial principal permeable. Pulmones parcialmente insuflados, sin nódulos mayores a 3 mm. Bandas atelectasicas subsegmentarias hacia la porción declive de ambos campos pulmonares, posiblemente por hipoinsuflacion. Condensación-atelectasica del segmento posterior del LII. Leve derrame pleural bilateral, algo mayor a izquierda. No se observa derrame pericárdico. Corazón de tamaño normal. Grandes vasos mediastínicos de trayecto y calibre normales. Hernia hiatal por deslizamiento del fondo gastrico. El esófago presenta moderada cantidad de contenido hidroaéreo en su interior.No se observa linfonodos mediastínicos aumentados de tamaño.
IMPRESIÓN: Imágenes sugerentes de tromboembolismo pulmonar de aspecto agudo en las arterias para los segmentos basales del LII. Si se estima clínicamente necesario se podría complementar estudio con AngioTC. Opacidad en el segmento superior del LII, sugerente de infarto pulmonar. Condensación-atelectasica del segmento posterior del LII. Leve derrame pleural bilateral, algo mayor a izquierda. Hernia hiatal por deslizamiento del fondo gástrico.Distensión esofágica.